Tomografía computada de tórax
Descripción de hallazgos: Examen técnicamente adecuado, con buena opacificación de la arteria pulmonar y sus ramas, aunque con movimiento respiratorio lo que dificulta su interpretación. No se observan defectos de llene en el árbol arterial pulmonar compatibles con trombos. Tronco de la arteria pulmonar de 29 mm de diámetro. Cámaras cardiacas de tamaño conservado, con relación VD/VI < 1. Placas ateromatosas calcificadas en el cayado aórtico. Como variante anatómica la arteria carótida común izquierda nace desde el tronco braquiocefálico derecho. En el mediastino superior se identifica una masa con densidad partes blandas de bordes bien definidos, conocida, que presenta algunas pequeñas calcificaciones. En este control mide de 65 x 34 x 50 mm en sus diámetros principales y determina desplazamiento de la tráquea a derecha. Linfonodos mediastínicas de hasta 10 mm, algunos de ellos con pequeñas calcificaciones. No se observa derrame pleural ni pericárdico. Árbol traqueo-bronquial principal permeable. Pulmones sin imágenes de condensación ni nódulos sospechosos. Cambios degenerativos multisegmentarios de la columna dorsolumbar, con hipercifosis y disminución de altura del cuerpo de L1. Lesiones focales hepáticas hipodensas de hasta 15 mm.
Impresión diagnóstica: Examen sin evidencias de tromboembolismo pulmonar. Masa del mediastino superior, con presencia algunas calcificaciones, conocida. Lesiones focales hepáticas de carácter indeterminado.